Tomografía computada de tórax
Hallazgos: Tráquea y bronquios principales permeables. No se observan focos de condensación ni nódulos pulmonares. No se identifica derrame pleural ni pericárdico. Corazón de tamaño normal. Grandes vasos mediastínicos permeables y de calibre conservado. Reservorio de quimioterapia en región pectoral derecha con catéter con extremo distal en la unión cavo atrial. No se observan linfonodos mayores a 10 mm. Cambios postquirúrgicos de esófago-entero anastomosis, sin masas adyacentes.
Impresión: Examen sin evidencia de diseminación secundaria.